INFORME DE TC DE TÓRAX
DESCRIPCIÓN DE HALLAZGOS: Árbol traqueo-bronquial principal permeable. Pulmones adecuadamente insuflados, sin imágenes de condensación ni nódulos. Opacidades reticulares bilaterales finas, de distribución periférica, que respetan el margen subpleural, asociadas a algunas bronquiectasias y bronquilectasias no han mostrado variaciones significativas. Superficies pleurales y pericardio sin alteraciones. Corazón de tamaño normal. Grandes vasos mediastínicos de trayecto y calibre normales. El tronco de la arteria pulmonar mide 23mm. No se observan linfonodos mediastínicos aumentados de tamaño. Esqueleto torácico sin lesiones.
IMPRESIÓN DIAGNÓSTICA: Sin signos de compromiso secundario intratorácico Enfermedad pulmonar difusa sin cambios significativos.